TC de tórax

Hallazgos:
Árbol tráqueo bronquial principal permeable. Pequeño traqueocele. No se observan focos de condensación. Al comparar con estudio previo han disminuido significativamente las opacidades en vidrio esmerilado. Actualmente se observa un tenue aumento atenuación en vidrio esmerilado y reticulado basal bilateral de predominio posterior. No se identifican bronquiectasias por tracción o panalización. Las imágenes nodulares descritas previamente sin cambios en los controles. Superficies pleurales sin engrosamientos o derrame. Arteria pulmonar de calibre conservado. Ateromatosis cálcica de la aorta. Vía venosa en vena cava superior. Corazón de tamaño normal. Ateromatosis coronaria. No se observa derrame pericárdico. Linfonodos mediastínicos menores de 10 mm. Catéter de quimioterapia con su extremo distal en aurícula derecha.

Impresión:
Examen sin hallazgos sugerentes de diseminación en el tórax o recidiva de su enfermedad. Leve aumento de atenuación en vidrio esmerilado de predominio bibasal que puede corresponder a imágenes residuales de su compromiso intersticial previo.